Tomografía computada de tórax

Hallazgos:
Árbol tráqueo-bronquial principal permeable. Aumento de calibre de aorta ascendente, mide 40 mm. Placas de ateroma calcificadas parietales en aorta y arterias coronarias. Tronco de arteria pulmonar aumentado de calibre hasta 42 mm. Opacidad nodular hipodensa en el núcleo del lóbulo inferior izquierdo que amputa el bronquio del segmento basal posterior y lateral, asociado condensación atelectásica a distal. Nódulo pulmonar periferico de 17 mm en la base del segmento apicoposterior del lobulo superior izquierdo. Opacidad pulmonar de 4 mm en el segmento lateral del lóbulo medio. Nódulos subpleurales izquierdos de hasta 5 mm. Pequeños nódulo pulmonares calcificados, benignos. Leve derrame pleural izquierdo. Engrosamiento pleural a nivel del receso costofrénico posterior izquierdo, asociado a compromiso del peritoneo adyacente. No se observa linfonodos mediastínicos aumentados de tamaño. Aumento de tamaño de la aurícula izquierda. Aplastamiento de cuerpo vertebral T9.

Impresión:
Lesión pulmonar central en el lóbulo inferior izquierdo de aspecto neoplásico, con atelectasia secundaria. Nódulos pulmonares bilaterales de naturaleza indeterminada, con uno dominante en el lóbulo superior izquierdo. Engrosamiento pleural con compromiso del peritoneo adyacente y leve derrame pleural izquierdo. Dilatación de aorta ascendente. Aumento de calibre de la arteria pulmonar que puede traducir hipertensión pulmonar. Aumento de tamaño de aurícula izquierda. Aplastamiento de cuerpo vertebral T9.